Descripción de hallazgos:
Tráquea y bronquios principales permeables. Pulmones sin focos de condensación Atelectasias subsegmentarias bibasales subpleurales. No se identifican nódulos mayores a 3 mm. Sin derrame pleural ni neumotórax. Corazón aumentado de tamaño, con gruesas calcificaciones en relación a la válvula aórtica y algunas placas cálcicas en arterias coronarias. Grandes vasos mediastínicos de trayecto normal. Calcificaciones escasas en el cayado y aorta descendente. En la porción tubular de la aorta no se observan calcificaciones. El calibre de la aorta ascendente es normal, mide 37 mm. Aumento de calibre de la arteria pulmonar, mide 32 mm a nivel del tronco. No se observan lesiones óseas traumáticas ni destructivas.

Impresión:
Valvulopatía aórtica. Discreta ateromatosis aorto-coronaria. Aumento de calibre del tronco de la arteria pulmonar, lo cual puede estar en contexto de hipertensión pulmonar. Cardiomegalia.